Informe de TC de tórax

Descripción de hallazgos:
Raíz y aorta torácica de calibre normal, con diámetro máximo en aorta ascendente de 36 mm. En particular se identifica moderada calcificación en segmento aórtico ascendente y algunas finas placas en región sinusal y del plano valvular aórtico. Troncos vasculares supraaórticos de origen convencional, elongados y con pequeñas calcificaciones parietales en subclavia derecha y origen de la carótida común izquierda. Corazón de tamaño conservado. Extensas calcificaciones en vasos coronarios. Pericardio fino, sin derrame ni adherencias al borde posterior del esternón. Superficies pleurales sin alteraciones. Vía aérea central principal permeable. No identifico focos de condensación ni nódulos pulmonares mayores de 5 mm. Opacidades pleuroparenquimatosas en ambos ápices pulmonares, de aspecto cicatricial. Discreto engrosamiento de los septos hacia ambas bases pulmonares y densidades reticulares de predominio derecho, inespecíficas. Linfonodos mediastínicos de tamaño normal. Algunos linfonodos hiliares derechos calcificados. Esqueleto torácico sin lesiones agresivas evidentes. En segmentos visibles del abdomen se identifican pequeñas calcificaciones en grupos caliciales de ambos riñones que pueden corresponder a litiasis y numerosos divertículos colónicos, sin signos de complicación.

Impresión diagnóstica:
Enfermedad ateromatosa vasos coronarios. Ateromatosis aórtica y de vasos supraaórticos, con moderada calcificación de la aorta ascendente. Nefrolitiasis bilateral. Divertículos colónicos sin signos de complicación.